Informe de TC de tórax

Hallazgos:
Nódulo pulmonar calcificado de 5 mm. en el lóbulo medio. Pequeño nódulo de 2 mm. adyacente a la cisura menor y nódulo de 5 mm. en el segmento posterior del lóbulo inferior derecho, no calcificado. Bandas lineales en los lóbulos inferiores, que pueden ser de origen cicatricial o bien atelectasias subsegmentarias. Leve dilatación bronquial cilíndrica en los lóbulos inferiores y la língula. No se observan focos de condensación. Superficies pleurales normales. Grandes vasos de configuración y calibre conservado. Ateromatosis aórtica. Corazón de tamaño normal. No se observa linfonodos mediastínicos aumentados de tamaño. Linfonodos hiliares derechos calcificados. Pequeño traqueocele superior derecho.

Impresión:
Granuloma calcificado en el pulmón derecho. Pequeños nódulos pulmonares derechos de aspecto tomográfico indeterminado que se sugiere controlar. Leves bronquiectasias basales bilaterales. Ateromatosis aórtica.